Informe de TC de tórax

Descripción de hallazgos:
Árbol traqueo bronquial, principal permeable. No se observan focos de condensación. Pequeños nódulos subpleurales derechos menores de 3 mm. Nódulo sólido de 4 mm en el segmento basal medial del lóbulo inferior derecho (imagen 143). Nódulo sólido de 3 mm en el segmento basal posterior del lóbulo inferior derecho (imagen 200). Nódulo sólido de 3 mm en el segmento basal posterior del lóbulo inferior izquierdo (imagen 205). Superficies pleurales sin alteraciones. Corazón de tamaño normal. Pericardio sin alteraciones. Grandes vasos mediastínicos de trayecto y calibre conservado. No se identifican linfonodos mediastinos aumentados de tamaño. Esqueleto torácico sin lesiones destructivas. Tornillo de fijación en cabeza humeral derecha. Hígado de forma y tamaño conservados, con disminución difusa de su densidad. Nódulo suprarrenal derecho de 10 mm y -1 UH.

Impresión:
Pequeños nódulos pulmonares de naturaleza indeterminada. Esteatosis hepática difusa. Nódulo suprarrenal derecho compatible con adenoma.